Informe de TC de tórax
Hallazgos: Árbol tráqueo-bronquial principal permeable. No se observan imágenes de condensación ni nódulos, tampoco signos de contusión ni laceración del parénquima. Grandes vasos mediastínicos de trayecto y calibre normal. No se observan defectos de llene en el árbol arterial pulmonar compatibles con trombos. Tronco de la arteria pulmonar de 26 mm de diámetro. Cámaras cardiacas de tamaño conservado, con relación VD/VI < 1. No se observa derrame pleural. No se observa linfonodos mediastínicos aumentados de tamaño. Corazón de tamaño normal. En ventana ósea no se aprecian lesiones traumáticas ni destructivas.
Impresión: Examen sin evidencia de lesiones traumáticas intratorácicas.